TC DE TÓRAX

HALLAZGOS:
Han aumentado de tamaño las cavitaciones de los nódulos pulmonares bilaterales y de los focos de condensación. Atelectasia y condensación de gran parte del lóbulo inferior derecho. Leve derrame pleural izquierdo. Estructuras del mediastino sin cambios. No se observa adenopatías. Sonda enteral avanzada a abdomen. Catéter yugular derecho con extremo distal en vena cava superior. Resto sin cambios significativos.